TC DE TÓRAX
HALLAZGOS: Árbol tráqueo-bronquial principal permeable. Grandes vasos mediastínicos de trayecto y calibre normal. Pulmones bien insuflados, con opacidades aisladas en vidrio esmerilado en los lóbulos superiores, lo que se asocia a signos de atrapamiento aéreo en las fases espirativas no se observan nódulos. No se observa derrame pleural. No se observa linfonodos mediastínicos aumentados de tamaño. Corazón de tamaño normal.
IMPRESIÓN DIAGNÓSTICA: Signos de atrapamiento aéreo. Opacidades aisladas en vidrio esmerilado en los lóbulos superiores que pueden estar en el contexto de cuadro inflamatorio-infeccioso en evolución